Descripción de hallazgos: Árbol tráqueo-bronquial principal permeable. Pulmones bien insuflados, de estructura normal. En segmento posterior de LSD, se observa una opacidad en banda, de bordes espiculados de 2.3 x 1 cm, con una calcificación redondeada excéntrica, asociada a bronquiectasia proximal y retracción pleural, sin variaciones significativas respecto de examen anterior. Imagen quística de de 9.8 mm. en región periférica del mismo segmento. Opacidad lineal periférica, irregular, en segmento apicoposterior de LSI, compatible con imagen cicatricial. No se observa derrame pleural. Grandes vasos mediastínicos de trayecto y calibre normales. La aorta ascendente mide 33mm y la porción descendente mide 23 mm. El tronco de la arteria pulmonar mide 24mm. Corazón de tamaño normal. No se observa linfonodos mediastínicos aumentados de tamaño.
Impresión diagnóstica: Sin signos sugerentes de enfermedad pulmonar intersticial. La opacidad descrita en el lóbulo superior derecho no presenta variaciones respecto a estudio previo.